TC DE TÓRAX
HALLAZGOS: Árbol tráqueo-bronquial principal permeable. Grandes vasos mediastínicos de trayecto y calibre normal. Pulmones bien insuflados, sin imágenes de condensación ni nódulos. No se observa derrame pleural. No se observa linfonodos mediastínicos aumentados de tamaño. Corazón de tamaño normal. Incidentalmente se observan múltiples imágenes hipodensas hepáticas que podrían corresponder a quistes. Litiasis renal derecha de 3 mm.
IMPRESIÓN: Examen intratorácico sin hallazgos patológicos.